Informe de TC de tórax
Descripción de hallazgos: Árbol traqueo-bronquial principal permeable. Atelectasia y bronquiectasias del segmento superior del lóbulo inferior derecho. Sin imágenes de condensación ni nódulos. Bulas apicales a izquierda de hasta 29 mm. Inmediatamente inferior a ellas se observa una opacidad lineal retráctil, con aspecto de sutura. Leve enfisema paraseptal en ápice derecho, con clips quirúrgico en el ápice. No se observa derrame pleural ni signos de neumotórax. Corazón de tamaño normal. Grandes vasos mediastínicos de trayecto y calibre normales. No se observan linfonodos mediastínicos aumentados de tamaño. Esqueleto torácico sin lesiones.
Impresión: Atelectasia y bronquiectasias del segmento superior del lóbulo inferior derecho. Bulas apicales izquierdas. Leve enfisema paraseptal derecho.